TC de tórax

Descripción de hallazgos:
Adecuado contraste de arteria pulmonar y ramas principales. Leve artefacto de movimiento cardíaco. No se observan defectos de llene sugerentes de trombos ni a lo largo de la arterial pulmonar. Tronco de la arteria pulmonar de calibre normal, mide 22 mm. Corazón de tamaño normal, con una relación VD - VI menor a 1. Aorta torácica de calibre normal. Linfonodos mediastínicos normales. Vía aérea principal permeable. No se observan focos de condensación. Pequeño nódulo pulmonar de 4 mm. En el segmento anterior del lóbulo superior izquierdo. Mínimo enfisema paraseptal en lóbulos superiores. No se observa derrame pleural. Esqueleto torácico sin lesiones destructivas.

Impresión:
Examen sin evidencias de tromboembolismo pulmonar. Leve enfisema pulmonar. Pequeño nódulo pulmonar izquierdo de naturaleza indeterminada.